Tomografía computada de tórax

Descripción de hallazgos:
Árbol traqueo-bronquial principal permeable. Persisten opacidades en banda perihiliares bilaterales y el engrosamiento apical, de aspecto residual y algunas bronquiolectasias en el lóbulo inferior derecho, sin cambios significativos. No se observa focos de condensación. Pequeño nódulo de 5 mm en el segmento basal lateral del lóbulo inferior derecho (imagen 209), sin variaciones. No se observa derrame pleural. Corazón de tamaño normal. No se identifica derrame pericárdico. Grandes vasos mediastínicos de trayecto y calibre normal. Reservorio subcutáneo pectoral derecho, con catéter con extremo distal en vena cava superior. Disminución de tamaño de la masa mediastínica anterior, actualmente corresponder a un tejido con densidad de partes blandas que se extiende desde la superficie inferior de la vena innominada hacia caudal, contactando el pericardio, sin efecto de masa ni invasión de estructuras adyacentes, mide 62 x 11 x 64 mm en sus diámetros transverso, anteroposterior y longitudinal respectivamente, en estudio previo medía (11.5 x 6,8 x 2.1 cm). No se observa adenopatías mediastínicas. No se observa lesión infiltrativa en el esqueleto torácico.

Impresión:
Control de masa del mediastino anterior, de significativo menor tamaño que en estudio previo. Pequeño nódulo pulmonar derecho, de naturaleza indeterminada, sin cambios.